TOMOGRAFÍA COMPUTADA DE TÓRAX
HALLAZGOS: Árbol traqueo-bronquial principal permeable. Pulmones adecuadamente insuflados, sin imágenes de condensación. Nódulos pulmonares bilaterales sin cambios significativos respecto a examen previo. Superficies pleurales y pericardio sin alteraciones. Corazón de tamaño normal. Grandes vasos mediastínicos de trayecto y calibre normales. Esqueleto torácico sin lesiones de aspecto maligno. Imágenes compatibles con hemangioma en vértebras T6 y T10, sin cambios. Nódulo tiroideo derecho de 5 mm de diámetro. Diminución de calibre de la arteria vertebral izquierda.
IMPRESIÓN: Nódulos pulmonares bilaterales, de naturaleza indeterminada, sin cambios significativos respecto a estudio previo. Nódulo tiroideo derecho.